Informe de TC de tórax

Descripción de hallazgos:
El árbol tráqueo bronquial principal se observa permeable. Las estructuras vasculares mediastínicas no presentan alteraciones. Cámaras cardíacas de tamaño normal. No se observa derrame pericárdico . No se observa derrame pleural. Pulmones bien insuflados sin sombras de condensación. No se observa nódulos pulmonares. Placas calcificadas en las paredes aórticas y algunas de sus ramas.

Impresión diagnóstica:
Sin evidencias de extensión intratorácica de su enfermedad de base. Ateromatosis calcica aortica.